Descripción de hallazgos: Examen técnicamente adecuado, con buena opacificación del tronco arterial pulmonar y sus ramas. No se identifican defectos de llene en el árbol arterial pulmonar. El tronco de la arteria pulmonar mide 24 mm. Cámaras cardíacas de tamaño conservado con relación VD / VI menor a 1. Grandes vasos mediastínicos de calibre y trayecto normales. Ateromatosis de vasos supraaórticos, aórtica y en ambas coronarias. No se identifican linfonodos mediastínicos mayores de 10 mm. Leve - moderado derrame pleural bilateral. Pericardio fino. Tráquea y bronquios principales permeables. Leve engrosamiento bronquial bilateral de predominio perihiliar. Algunas opacidades de pequeño tamaño e inespecificas en parenquima, la mayor en apez izquierd. No se observan focos de condensación pulmonar. Tampoco hay nódulos pulmonares sospechosos. No se identifica lesiones óseas traumáticas ni destructivas.
Impresión: Examen negativo para tromboembolismo pulmonar. Leve a moderado derrame pleural bilateral, mayor derecha. Tenue opacidad en parenquima en apex izquierdo, inespecifica. Controlar Discreto engrosamiento bronquial bilateral.